Descripción de hallazgos: Árbol traqueobronquial principal permeable, algunas secreciones en bronquio fuente izquierdo. Se observa una masa pulmonar subpleural de 32 mm en el segmento anterior de lóbulo superior izquierdo, con densidad partes blandas, redondeada, lobulada, de bordes bien definidos, con algunas áreas de menor densidad que sugieren necrosis. No se identifican focos de condensación, nódulos sospechosos ni otras masas. No se identifica derrame pleural, leve derrame pericárdico. Corazón de tamaño normal. Grandes vasos mediastínicos de trayecto y calibre normal. No se identifican adenopatías mediastínicas ni hiliares. Leves cambios inflamatorios en la región anterior del mediastino adyacente a la lesión descrita. No se identifican lesiones óseas en el tórax. Algunas áreas de enfisema subcutáneo abdominal superior. Nódulo mamario derecho al lado de 17 mm. Engrosamiento plano cutáneo de la región axilar derecha.
Impresión: Lesión masiforme superior izquierda, de naturaleza indeterminada. Considerar dentro del diagnóstico diferencial un foco de abscedación pulmonar y una lesión secundaria por vasculitis (Granulomatosis con poliangeitis), dado el antecedente clínico. Nódulo de mama derecha como hallazgo incidental.